TOMOGRAFÍA COMPUTADA DE TÓRAX
HALLAZGOS: Examen técnicamente adecuado, con buena opacificación de la arteria pulmonar y sus ramas. No se observan defectos de llene en el árbol arterial pulmonar compatibles con trombos. Tronco de la arteria pulmonar de calibre aumentado, mide 30 mm de diámetro. Cámaras cardiacas de tamaño conservado, con relación VD/VI < 1. Grandes vasos mediastínicos sin alteraciones. Ateromatosis aórtica. Árbol traqueo-bronquial principal permeable. Extenso foco de condensación del lóbulo inferior izquierdo, rodeado de opacidades en vidrio esmerilado, que compromete principalmente el segmento superior, con un área de cavitación central con nivel hidroaéreo.. Adyacente al foco de condensación, en el segmento basal antero medial y lateral, se observan dos nódulos de 18 y 28 mm respectivamente. Superficies pleurales y pericardio sin alteraciones. No se observan linfonodos mediastínicos aumentados de tamaño. Esqueleto torácico sin lesiones traumáticas ni infiltrativas evidentes. Incidentalmente se identifican signos de daño hepático crónico asociado a líquido libre abdominal perihepático y periesplénico.
IMPRESIÓN: Examen sin evidencias de tromboembolismo pulmonar. Extensa área de condensación del lóbulo inferior izquierdo, con imagen cavitada en su espesor. En el diagnostico diferencial considerar neumonia necrotizante. No es posible descartar un absceso pulmonar en formación. Aumento de calibre de la arteria pulmonar. Signos de daño hepático crónico. Ascitis.